TC de tórax

Hallazgos:
Árbol traqueobronquial principal permeable. En el presente estudio ha disminuido el derrame pleural bilateral conocido, siendo actualmente leve a derecha y ya no identificando a izquierda. Determina atelectasias subsegmentaria de los segmentos basales del lóbulo inferior derecho. Reexpansión del de lóbulo superior. Persisten algunas bandas atelectásicas basales izquierdas. No se identifican imágenes de condensación. Grandes vasos mediastínicos de calibre conservado. Escasas placas ateromatosas parietales aórticas. Corazón de tamaño normal. No se observa derrame pericárdico. Linfonodos mediastínicos menores de 10 mm sin cambios. Esqueleto torácico sin lesiones destructivas o traumáticas evidentes. Catéter venoso central subclavio izquierdo con extremo distal en aurícula derecha.

Impresión:
Derrame pleural derecho leve, de menor cuantía, con atelectasias subsegmentarias basales izquierdas. Resolución del derrame pleural izquierdo.